DESCRIPCIÓN DE HALLAZGOS:
Árbol traqueo-bronquial principal permeable. Persisten opacidades en banda perihiliares bilaterales, asociadas a vidrio esmerilado y algunas bronquiolectasias aisladas, de predominio en los lóbulos superiores. Han aparecido focos de condensación en el segmento superior del lóbulo inferior derecho, asociado a vidrio esmerilado y algunos nódulos centrolobulillares. Han aparecido nódulos pulmonares bilaterales (al menos 10), de distribución al azar, el de mayor tamaño de 8 mm ubicado en el segmento anterior del lóbulo superior izquierdo, (serie 1, imagen 130) El nódulo pulmonar descrito en examen previo ubicado en segmento basal lateral del lóbulo inferior derecho (serie 1, imagen 193), sin cambios significativos. No se observa derrame pleural ni pericárdico. Corazón de tamaño normal Grandes vasos mediastínicos de trayecto y calibre conservados. No se observa linfonodos mediastínicos, hiliares ni supraclaviculares aumentados de tamaño. Disminución de tamaño del tejido con densidad de partes blandas hipovascular mediastínico anterior, contactando el pericardio, sin efecto de masa ni invasión de estructuras adyacentes, mide aproximadamente 53 x 11 x 47 mm, en sus diámetros transverso, anteroposterior y longitudinal respectivamente, en estudio previo media (62 x 11 x 64 mm). Esqueleto torácico sin lesiones traumáticas ni infiltrativas. Reservorio de quimioterapia subcutáneo pectoral derecho con catéter con extremo distal en vena cava superior.

IMPRESIÓN DIAGNÓSTICA:
Control de masa mediastínica anterior, de menor tamaño que en examen previo Nódulos pulmonares bilaterales, de naturaleza indeterminada, no presentes en examen previo. Focos de condensación en el lóbulo inferior derecho, de aspecto inflamatorio. Cambios de aspecto post actínico en las regiones mediales de ambos pulmones.